TC de tórax
Hallazgos: Árbol tráqueo-bronquial principal permeable. Condensación nodular peribroncovascular en el segmento anterior del lóbulo inferior derecho. Densidades nodulares periféricas de contornos mal definidos en ambos lóbulos superiores. Engrosamiento de del intersticio peribroncovascular y septal en bases y lóbulos superiores, sugerente de edema intersticial. Derrame pleural leve bilateral. Linfonodos en ventana aortopumonar, paratraqueal inferior derecho, aumentado de tamaño hasta 14 mm en el eje menor. Linfonodos hiliares levemente aumentados de tamaño. Aumento del tamaño de la aurícula izquierda. Resto de cámaras cardiacas de tamaño conservado. Calcificaciones finas en la válvula aórtica y mitral. Grandes vasos mediastínicos de trayecto normal. Tronco de la arteria pulmonar de calibre aumentado, con calibre de 33 mm. Calcificaciones en arterias coronarias y en la aorta. Marcapasos en pared torácica izquierda, con electrodo en ventrículo derecho.
Impresión diagnóstica: Condensación focal en el lóbulo inferior derecho y densidades nodulares en ambos lóbulos superiores, que pueden corresponder a focos inflamatorios-infecciosos. Cardiomegalia. Signos de hipertensión pulmonar. Signos de edema intersticial. Adenopatías mediastínicas e hiliares, posiblemente reactivas. Calcificaciones finas en válvulas mitral y aórtica. Ateromatosis cálcica de las arterias coronarias y aorta.